Hallazgos: Árbol tráqueo-bronquial principal permeable. Remanente tímico normal Grandes vasos mediastínicos de trayecto y calibre normal. Pulmones bien insuflados, sin sombras de condensación ni nódulos. Superficies pleurales normales Corazón de tamaño normal. La aorta ascendente mide 32 mm y la descendente 23 mm. La arteria pulmonar principal mide 29 mm Linfonodos mediastínicos sin alteraciones
Impresión diagnóstica: Examen sin hallazgos patológicos.